Tomografía computada de tórax

Hallazgos:
Vía aérea principal permeable. Divertículo traqueal. No se observan imágenes de condensación. No se observa derrame pleural. Corazón de tamaño aumentado, crecimiento de aurícula izquierda. Pericardio sin alteraciones. Aorta torácica de calibre normal, dilatación del tronco de arteria pulmonar a 32 mm. No se observan linfonodos mediastínicos aumentados de tamaño. Hernias diafragmáticas anterior y posteriores bilaterales pequeñas, con contenido adiposo. Esqueleto torácico sin evidencia de lesiones infiltrativas.

Impresión:
Sin evidencia de diseminación torácica. Signos de hipertensión pulmonar, crecimiento aurícula izquierda.